Informe de TC de tórax

Hallazgos:
Vía aérea central permeable. Tranquea permeable con morfología en “vaina de sable”. Engrosamiento bronquial difuso. Vidrio esmerilado parcheado en lóbulos superiores y, en menor medida, en lóbulo inferior derecho. Pequeños focos de condensación peribroncovasculares en ápice derecho. Nódulo pulmonar sólido de 7 mm (imagen 102) en el segmento anterior del lóbulo superior derecho. Enfisema pulmonar centroacinar confluente, de predominio en lóbulos superiores y paraseptal leve. Retículo periférico de lóbulo medio y lóbulo inferior derecho, sin panal ni bronquiectasias por tracción. Patrón de atenuación en mosaico, con áreas de atrapamiento aéreo del pulmón izquierdo y lóbulo medio. No identifico derrame pleural ni neumotórax. Corazón de tamaño normal, sin derrame pericárdico. Ateromatosis aórtica y coronaria. No se observaron adenopatías. Linfonodos paratraqueales inferiores derechos con algunas calcificaciones. No observo lesiones óseas de aspecto agresivo. Cambios degenerativos de la columna con formación de puentes óseos desde T8 a T11. Cirrosis hepática con ascitis moderada-severa e imágenes serpiginosas sugerentes de várices esofagogástricas y circulación colateral esplenorrenal.

Impresión:
Focos de condensación del lóbulo superior derecho. Enfisema pulmonar extenso. Signos de enfermedad pulmonar intersticial, con patrón indeterminado para neumonía intersticial usual. Vidrio esmerilado en lóbulos superiores, pudiera ser de origen inflamatorio o reflejar enfermedad intersticial. Signos de bronquiolitis constrictiva. Nódulo pulmonar del lóbulo superior derecho, de naturaleza indeterminada.. Ateromatosis aorto-coronaria. Cirrosis hepática con signos de hipertensión portal.